TC de tórax
Hallazgos: Árbol traqueo-bronquial principal permeable. Parénquima pulmonar sin imágenes de condensación. Pequeños nódulos de 2 mm en segmentos superior del LID (imagen 75) y en segmento apicoposterior del LSI (imagen 21). Banda parenquimatosa en LII, de aspecto cicatricial. Corazón de tamaño normal. No se observa derrame pericárdico. Grandes vasos mediastínicos de trayecto y calibre normales. Ateromatosis calcificada aortica y de sus ramas corornarias y troncos supraaórticos, con placa ulcerada en el segmento distal de la aorta descendente torácica. No se observan linfonodos mediastínicos aumentados de tamaño. No se observa derrame pleural. Esqueleto torácico sin lesiones óseas destructivas. Cambios degenerativos de la columna dorsal. Hernias diafragmáticas posteriores, con contenido adiposo.
Impresión: Pequeños nódulos pulmonares bilaterales de aspecto inespecífico. Ateromatosis calcificada aortocoronaria, con placa ulcerada en aorta descendente distal.